DESCRIPCIÓN DE HALLAZGOS: Examen técnicamente adecuado, con buena opacificación de la arteria pulmonar y sus ramas. No se observan defectos de llene en el árbol arterial pulmonar compatibles con trombos. Tronco de la arteria pulmonar dilatado ( 39 mm de diámetro). Dilatación del VD, con relación VD/VI > 1. Aorta de trayecto y calibre normal. Linfonodos mediastínicos paratraqueales derechos discretamente aumentados de tamaño. Superficies pleurales y pericardio sin alteraciones. Árbol traqueo-bronquial principal permeable. Pulmones adecuadamente insuflados. Tenues opacidades centrolobulillares en ambos pulmones. Esternotomía media. Asas de alambre de esternotomía indemenes.
IMPRESIÓN: Signos de hipertensión pulmonar.